HALLAZGOS: Estudio espirado. Drenaje pleural tipo pig tail en seno costofrenico izquierdo. Árbol traqueo bronquial principal de calibre conservado y permeable. Masa pulmonar de 7 cm. del lóbulo superior izquierdo, asociado a engrosamientos septales del campo izquierdo. Múltiples nodulos en ambos campos pulmonares de distintos tamaños distribuidos al azar. Ocupación del espacio pleural izquierdo, asociado a realce lineal de las pleuras parietal y visceral, con un fino tabique en tercio superior. Aorta torácica, tronco de arteria pulmonar y troncos arteriales supraaórticos de calibres normales, con algunas placas calcificadas aórtico parietales. Numerosas adenopatías mediastínicas, las de mayor tamaño son subcarinales y miden hasta 20 mm en su eje menor. Corazón de tamaño normal sin derrame pericárdico. En cortes abdominales superiores se identifican algunas lesiones focales hipovasculares hepáticas. Lesiones escleroticas vertebrales y costales, con aspecto de implantes secundarios.
IMPRESIÓN: Derrame pleural izquierdo tabicado y con realce pleural. Masa pulmonar izquierda de aspecto neoplásico, asociado a múltiples implantes secundarios pulmonares, hepaticos y oseos y signos de diseminación linfática con adenopatías mediastínicas.